Hallazgos: Árbol tráqueo-bronquial principal permeable. Grandes vasos mediastínicos de trayecto y calibre normal. Pulmones bien insuflados, sin imágenes evidentes de condensación. Numerosos nodulos pulmonares (al menos 20), uno de ellos calcificado, no mayores de 2 a 3 mm de diámetro. No se observa derrame pleural. No se observa linfonodos mediastínicos aumentados de tamaño. Corazón de tamaño normal.
Impresión: Nódulos pulmonares bilaterales de naturaleza indeterminada.